Informe de TC de tórax
Hallazgos: Vía aérea principal permeable. Condensación y atelectasia parcial de los lóbulos inferiores. Leve derrame pleural bilateral. No se observa neumotórax. Grandes vasos mediastínicos de trayecto conservado, con extensas placas de ateroma mixtas parietales aórticas y en troncos supraaórticos, algunas de superficie irregular en la aorta descendente. Corazón de tamaño conservado. Calcificaciones en arterias coronarias. Defectos de llene centrales y dilatación de ramas segmentarias de los lóbulos inferiores, compatibles con trombos. Linfonodos mediastínicos de tamaño normal. Sonda enteral con extremo avanzado al abdomen.
Impresión: Condensación y atelectasia parcial de los lóbulos inferiores. Leve derrame pleural bilateral. Tromboembolismo pulmonar segmentario y subsegmentario bilateral. Ateromatosis cálcica aórtica, de troncos supraaórticos y de arterias coronarias.